Tomografía computada de tórax
Hallazgos: Tráquea y bronquios principales permeables. Enfisema pulmonar moderado a severo bilateral. Se observa múltiples nódulos pulmonares, los de mayor tamaño ubicados en el segmento posterior del lóbulo superior derecho, mide 9 mm, otro ubicado en la cisura izquierda, mide 8 mm. Aorta y arteria pulmonar de calibre normal. Aorta tortuosa. No hay adenopatías mediastínicas. Corazón de tamaño normal. No se demostró lesiones óseas.
Impresión diagnóstica: Enfisema pulmonar severo, nódulos pulmonares de aspecto indeterminado.